Tomografía computada de tórax

Hallazgos:
Árbol tráqueo-bronquial principal permeable. Grandes vasos mediastínicos de calibre normal. Arteria carótida común izquierda emerge del tronco braquiocefalico derecho (variante anatómica). Escasas imágenes quisticas pulmonares bilaterales pequeñas (no mayores de 6 mm), sin cambios. Pulmones bien insuflados, sin imágenes de condensación ni nódulos. Las densidades centrolobulillares descritas en examen del año 2010 ya no están presentes. No se observa derrame pleural. No se observa linfonodos mediastínicos aumentados de tamaño. Corazón de tamaño normal.

Impresión:
Pequeñas imágenes quísticas pulmonares sin cambios en 2 años de evolución. .